INFORME DE TC DE TÓRAX

HALLAZGOS:
Aorta torácica de calibre y trayecto conservados en todos sus segmentos. No se identifican flaps de disección, hematomas intramurales ni imágenes sugerentes de seudoaneurismas. Tronco de la arteria pulmonar de calibre normal, mide 27 mm de diámetro. Corazón de tamaño normal. No se identifica engrosamiento ni derrame pericárdico. Grandes vasos mediastínicos de trayecto y calibre conservado. Árbol traqueo-bronquial principal permeable. No se observan focos de condensación ni nódulos sospechosos. No se identifica engrosamiento ni derrame pleural. Tampoco signos de neumotórax. No se observan adenopatías hiliares ni mediastínicas Esqueleto torácico sin lesiones óseas traumáticas ni destructivas.

IMPRESIÓN:
Examen sin hallazgos de significado patológico.